Descripción de hallazgos:
Árbol tráqueo-bronquial principal permeable. Calcificaciones tráqueo bronquiales. Atelectasia en los segmentos superior, basal medial, basal posterior y basal lateral del lóbulo inferior derecho, y en parte del lóbulo medio. No se observa nódulos pulmonares mayores de 4 mm. Enfisema centroacinar en lóbulos superiores. Derrame pleural bilateral, severo a derecha y de leve cuantía a izquierda. No se observa linfonodos mediastínicos aumentados de tamaño. Corazón de tamaño aumentado. Derrame pericárdico de moderada cuantía. Prótesis valvular aórtica. Grandes vasos mediastínicos de trayecto y calibre normal. Calcificaciones parietales aórticas Marcapasos en la pared del hemitórax izquierdo, con cable del electrodo continuo, que alcanza el ápice del ventrículo derecho. Esternotomía no consolidada, con suturas de alambre continua. Leve liquido retroesternal, sin colección ni gas. Suturas metálicas cutáneas. Espondilosis dorsal.

Impresión:
Atelectasia en los lóbulos inferior y medio del pulmón derecho. Derrame pleural bilateral, de mayor cuantía a derecha. Cardiomegalia. Enfisema leve. Esternotomía no consolidada. Ateromatosis cálcica aórtica.